Informe de TC de tórax
Hallazgos: Árbol tráqueo bronquial permeable, hasta la carina donde se observa contenido hidroaéreo intra luminal asociado a atelectasia del lóbulo medio e inferior derecho. Se identifica gran masa infiltrativa en el hemitórax derecho que ocupa principalmente del lóbulo inferior, el cual se observa atelectásico. Se extiende hacia la región hiliar, rodeando los bronquios y vasos y hacia el lóbulo medio. Este último, también se observa atelectásico. La lesión invade la pared torácica, particularmente las 7ª, octava y novena costilla y alcanza los planos musculares. En la región hiliar y el mediastino la masa descrita se confunde con las adenopatías hiliares y subcarinales. Signos de invasión de las venas pulmonares derechas y arteria pulmonar inferior. Severo derrame pleural derecho de densidad líquida. Descenso del diafragma ipsilateral. Laminar derrame pleural izquierdo. El lóbulo superior derecho presenta engrosamiento peribronquial moderado, con disminución de volumen asociado a vidrio esmerilado. Nódulo central de 16 mm. En el pulmón izquierdo se identifican zonas de enfisema paraseptal y numerosos nódulos, el mayor de ellos de hasta 16 mm. compatibles con metástasis. Engrosamiento de la cisura a izquierda con nódulos peri linfáticos y vidrio esmerilado subpleural. Adenopatía paratraqueal inferior derecha de 13 mm. Grandes vasos de calibre normal, permeables. Ateromatosis aórtica y coronaria. Corazón de tamaño normal. Derrame pericárdico leve.
Impresión: Masa pulmonar derecha infiltrativa con signos de invasión hiliar, mediastínica y extensa invasión de la pared torácica. Atelectasia de lóbulo medio y lóbulo inferior derecho secundario. Severo derrame pleural derecho. Metástasis pulmonares. Leve derrame pericárdico. Ateromatosis aórtica y coronaria.